TC DE TÓRAX
DESCRIPCIÓN DE HALLAZGOS: Via aérea traqueo bronquial principal permeable. Pulmones sin imágenes de consolidación ni nódulos mayores de 4 mm. Pequeñas opacidades lineales en el segmento basal anterior del lóbulo inferior derecho de aspecto cicatricial, sin cambios respecto a estudio anterior. Superficies pleurales y pericardio sin alteraciones. Corazón de tamaño normal. Tejido tímico presente en mediastino anterior Grandes vasos mediastínicos de trayecto y calibre normales. No se observan linfonodos mediastínicos aumentados de tamaño ni lesiones óseas de aspecto agresivo.
IMPRESIÓN: Estudio sin evidencias de diseminación secundaria intratorácica.